TOMOGRAFÍA COMPUTADA DE TÓRAX
HALLAZGOS: Respecto al estudio previo, en el actual ya no es visible la masa ubicada en el plano pleural a nivel del seno costofrénico derecho, donde actualmente solo se observa un derrame pleural de leve cuantía, que no exhibe realce significativo de las hojas pleurales ni evidentes nódulos. El árbol traqueo bronquial se presenta permeable. Persiste cicatriz plana en el lóbulo superior derecho post radioterapia. No se observa nódulos ni masas pulmonares. En el mediastino se identifica linfonodos de tamaño normal en la región aortopulmonar. Dilatación difusa del esófago torácico sin engrosamiento parietal. Aorta torácica con ateromatosis en el arco, sin compromiso del lumen. Corazón de tamaño normal. Pericardio sin alteraciones.
IMPRESIÓN: Control de Ca de mama, imagen de secuela actínica del lóbulo superior derecho, sin variaciones. Derrame pleural derecho de leve cuantía. No se demuestra nódulos pulmonares.